Tomografía computada de tórax
Hallazgos: Vía aérea principal permeable, con engrosamiento difuso de sus paredes, dilatación de bronquios principales e irregularidad de la pared de la tráquea. Secreciones en el lumen de la tráquea. Enfisema pulmonar moderado de predominio paraseptal. Nódulos calcificadas en lóbulos superiores, benignos. Opacidades en vidrio esmerilado pulmonares bilaterales en lóbulos superiores. No se observa focos de condensación. Densidades pleuropulmonares apicales de aspecto residual. Derrame pleural bilateral leve a moderado, sin signos de complicación. Grandes vasos mediastínicos de calibre conservado. Extensas calcificaciones parietales aórticas. Corazón de tamaño normal. Calcificaciones coronarias. No se observa derrame pericárdico. Linfonodos mediastínicos e hiliares no mayores de 10 mm. Acuñamiento de cuerpos vertebrales dorsales medios. Fracturas costales derechas múltiples y del tercer arco costal anterior izquierdo, de aspecto antiguo.
Impresión: Vidrio esmerilado en lóbulos superiores, que puede ser de origen inflamatorio. Derrame pleural bilateral moderado. Enfisema pulmonar. Ateromatosis aortocoronaria.